Tomografía computada de tórax

Descripción de hallazgos:
Árbol tráqueo-bronquial principal permeable. Grandes vasos mediastínicos de trayecto y calibre normal. Parénquima pulmonar de estructura normal, sin imágenes de condensación. Nódulo sólido de 3 mm en segmento basal lateral del lóbulo inferior derecho, ausente en examen previo. Atelectasia subsegmentaria lóbulo medio. Superficies pleurales normales. No se observa derrame pleural. No se observa linfonodos mediastínicos aumentados de tamaño. Corazón de tamaño normal. Leve cantidad de líquido pericárdico. Grandes vasos de trayecto y calibre conservado. Corazón de tamaño normal. Ascenso gástrico retroesternal, de aspecto normal. Leve disminución de altura del cuerpo vertebral de T9, sin cambios.

Impresión:
Ca de esófago operado. Ascenso gástrico. Aparición de un pequeño nódulo basal derecho.